TC de tórax
Hallazgos: Se obtuvo adecuado nivel de contraste de la arteria pulmonar y sus ramas, las que se demuestran de calibre normal y permeables, sin evidencias de tromboembolismo. Aorta torácica de calibre normal. Corazón de tamaño conservado sin dilatación de ventrículo derecho. Derrame pericárdico de leve cuantía, derrame pleural izquierdo laminar. Atelectasia pasiva de segmentos basales de ambos lóbulos inferiores mayor a izquierda. No observo adenopatías.
Impresión diagnóstica: Examen negativo para tromboembolismo. Leve derrame pericárdico y derrame pleural izquierdo. Atelectasias bibasales.